Informe de TC de tórax

Hallazgos:
Examen técnicamente adecuado, con buena opacificación de la arteria pulmonar y sus ramas. Defectos de llene centrales para los segmentos anterior del lóbulo medio, medial del lóbulo inferior derecho, y en la arteria pulmonar izquierda extendiéndose hacia la arteria lobar del lóbulo medio y hacia los segmentos anterior del lóbulo superior izquierdo y anterior del lóbulo inferior izquierdo. Tronco de la arteria pulmonar de 19 mm de diámetro. Cámaras cardiacas de tamaño conservado, con relación VD/VI < 1. Grandes vasos mediastínicos permeables. Como variante anatómica presenta "tronco bovino" en el cayado aórtico. Placas ateromatosas mixtas aórticas. No se observan linfonodos mediastínicos aumentados de tamaño. Pericardio sin alteraciones. Derrame pleural laminar bilateral, asociado a atelectasias pasivas. Árbol traqueo-bronquial principal permeable. No se observa imágenes de condensación ni nódulos pulmonares sospechosos mayores de 6 mm., imagen compatible con hamartoma en el lóbulo inferior izquierdo de 19 mm. Esqueleto torácico sin lesiones infiltrativas evidentes. Imagen hipodensa en el lóbulo tiroideo derecho de 24 mm.

Impresión:
Tromboembolismo pulmonar bilateral aguda, sin signos de sobrecarga ventricular. Derrame pleural bilateral laminar. Imagen compatible con hamartoma en el lóbulo inferior izquierdo Ateromatosis aórtica. Imagen hipodensa en el lóbulo tiroideo derecho, de ser clínicamente necesario caracterizar con ecografía.